TC DE TÓRAX

HALLAZGOS:
Examen técnicamente adecuado, con buena opacificación de la arteria pulmonar y sus ramas. No se observan defectos de llene en el árbol arterial pulmonar compatibles con trombos. Tronco de la arteria pulmonar levemente aumentado de tamaño, mide 34 mm de diámetro. Cámaras cardiacas de tamaño conservado, con relación VD/VI < 1.. Derrame pericárdico Grandes vasos mediastínicos sin alteraciones. Ateromatosis cálcica aortica y coronaria. No se observan linfonodos mediastínicos aumentados de tamaño. Superficies pleurales sin alteraciones. Árbol traqueo-bronquial principal permeable. Enfisema centrolobulillar. Nódulo solido de 6 mm en la lingula. Esqueleto torácico sin lesiones traumáticas ni infiltrativas evidentes.

IMPRESIÓN DIAGNÓSTICA:
Examen sin evidencias de tromboembolismo pulmonar. Dilatacion del tronco de la arteria pulmonar. Enfisema centrolobulillar. Nódulo pulmonar de naturaleza indeterminada. Ateromatosis aortocoronaria.